Tomografía computada de tórax
Antecedentes: Obs neumonía.
Hallazgos: Tráquea y bronquios permeables. Extenso foco de condensación comprometiendo la región posterior en el lóbulo superior izquierdo, adyacente a la cisura mayor. Banda atelectásicas en los lóbulos inferiores. No se observan nódulos sospechosos. Derrame pleural bilateral marginal. Aorta torácica de trayecto y calibre conservado. Arteria pulmonar levemente aumentada de calibre, mide 30 mm. Corazón de tamaño normal. Leve cantidad de líquido pericárdico. No se identifican adenopatías hiliares o mediastínicas. Estructura ósea sin lesiones destructivas o infiltrativas.
Impresión: Condensación pulmonar en el lóbulo superior izquierdo compatible con neumonía. Derrame pleural marginal bilateral.